Hallazgos:
Vía aérea principal permeable. Leve derrame pleural bilateral. Atelectasia parcial de los lóbulos inferiores, en relación al derrame. No se observa focos de condensación. Pequeño nódulo en vidrio esmerilado de 4 mm en el segmento apical del lóbulo superior derecho, no se observa nódulos de carácter sospechoso. Grandes vasos mediastínicos permeables y de calibre normal, placas de ateroma parietales aórticas. Corazón aumentado de tamaño por dilatación leve del VI. Extensas calcificaciones coronarias. Adelgazamiento de la pared septoapical del VI, con una imagen hipodensa lineal subendocárdica y calcificaciones. No se observa derrame pericárdico. No se observaron adenopatías ni lesiones óseas de carácter agresivo. Exostosis del octavo arco costal derecho.

Impresión diagnóstica:
Leve derrame pleural bilateral. Atelectasias en lóbulos inferiores. Ateromatosis aortocoronaria. Leve dilatación del VI, con secuela de infarto septoapical.